TC DE TÓRAX

DESCRIPCIÓN DE HALLAZGOS:
Árbol tráqueo-bronquial principal permeable. No se evidencia focos de condensación. Tenues opacidades subpleurales en los lobulos inferiores por hipoinsuflación (desaparecen en los cortes en decúbito prono).. No se evidencia derrame pleural ni neumotórax. No hay adenopatías mediastínicas ni hiliares aumentadas de tamaño. Grandes vasos mediastínicos de calibre y trayecto conservado. Se observa múltiples placas de ateromas a nivel de arteria braquiocefálica, subclavia izquierda y aorta, al igual que en arterias coronarias. Corazón de tamaño conservado. Nódulo calcificado a nivel de glándula tiroides, de 7 mm de diámetro.

IMPRESIÓN:
Ateromatosis cálcica de aorta, principales ramas y arterias coronarias. Nódulo tiroideo calcificado.